Informe de TC de tórax
Descripción de hallazgos: Vía aérea principal permeable. No se observan imágenes de condensación. Persisten tres nódulos pulmonares de 4 mm en el segmento posterior del lóbulo superior derecho, de 5 mm paracisural derecho y 3 mm en segmento anterior del lóbulo superior izquierdo, sin cambios respecto a estudio previo. No se observa derrame pleural. Grandes vasos mediastínicos de calibre conservado. Corazón de tamaño normal. Linfonodos mediastínicos de tamaño normal. Imágenes focales hipodensas hepáticas sin cambios. Pequeño nódulo suprarrenal izquierdo de 12 mm sin variaciones.
Impresión: Pequeños nódulos pulmonares bilaterales sin cambios. Resto del estudio sin variaciones significativas.